Informe de TC de tórax

Descripción de hallazgos:
Árbol traqueo-bronquial principal permeable. No se observa focos de condensación ni nódulos de carácter sospechoso. Cisura accesoria en el lóbulo superior izquierdo, como variante anatómica. Corazón de tamaño normal. Grandes vasos mediastínicos de calibre conservado. No se observa linfonodos mediastínicos mayores a 10 mm de diámetro. Esqueleto torácico sin lesiones traumáticas ni infiltrativas.

Impresión:
Sin hallazgos patológicos.